Tomografía computada de tórax
Descripción de hallazgos: Tráquea y bronquios de calibre normal, permeables. No se identifican nódulos pulmonares sospechosos ni áreas de condensación. Opacidad nodular poligonal subpleural en lóbulo medio con el aspecto de un linfonodo intrapulmonar (imagen 155). Tenues opacidades en vidrio esmerilado posiblemente por fenómenos de hipoinsuflación. Superficies pleurales y pericardio sin alteraciones. Grandes vasos mediastínicos de calibre y trayecto conservados. Corazón de tamaño normal. No se identifican adenopatías mediastínicas ni axilares. Esqueleto torácico sin lesiones infiltrativas ni destructivas evidentes. Pequeña imagen esclerótica en cuerpo vertebral de T5, con el aspecto de un foco de enostosis (1400 UH).
Impresión: Control Ca gástrico en etapificación. Examen sin evidencias de compromiso secundario en el tórax.